Tomografía computada de tórax

Hallazgos:
Tubo traqueal bien posicionado, sobre insuflación del balon, que determina dilatación de la tráquea. En relación al estudio previo ya no se observa contenido hemático en el lumen de la tráquea ni los bronquios, y tampoco hay evidencia de sangrado activo durante las fases del examen. Parénquima pulmonar parcialmente insuflado, ocupación de bronquios subsegmentarios en lóbulo medio y lóbulo inferior derecho. Consolidación atelectásica parcial con una imagen de infarto su espesor. Leve derrame pleural bilateral. Tronco de arteria pulmonar de calibre normal. Trombos suboclusivos en rama segmentaria de arteria pulmonar en lóbulo inferior derecho, y oclusivo en la rama subsegmentaria de lóbulo superior derecho, el resto de los trombos en ramas pulmonares se han resuelto. Aorta torácica de calibre normal, con ateroma leve del arco, troncos supraaórticos de calibre normal, permeable en segmento visible. Corazón aumentado de tamaño, calcificación parcial y engrosamiento velos de la de la válvula mitral. Dilatación severa de la aurícula izquierda con orejuela permeable. Septo interauricular aneurismático incurvado a derecha. Se han resuelto la mayor parte de los focos de condensación pulmonares bilaterales, opacidad residual tenue en vidrio esmerilado y pequeños focos residuales de consolidación en el lóbulo medio. La vena ácigos presenta dilatación varicosa a nivel del cayado, sin evidencia de sangrado en este estudio. Sonda enteral por esófago torácico con extremo distal a nivel gástrico. Vía venosa yugular derecha con trombo no oclusivo adosado en su región cervical, y extremo distal en la vena cava superior. Las imágenes de abdomen superior muestran defectos hipodensos en cuña en el riñón izquierdo, y en el bazo compatible con infartos.

Impresión diagnóstica:
Resolución de los signos de sangrado activo a la vía aérea, y significativa disminución de opacidades por impactación de material hemático en parénquima pulmonar, infarto en lóbulo inferior derecho. Significativa disminución de las imágenes de tromboembolismo pulmonar. Derrame pleural bilateral, de menor cuantía. Signos de valvulopatía mitral, dilatación severa de aurícula izquierda. Infartos renal izquierdo y esplénico. Trombo plano adosado a vía venosa central yugular derecha. Sobre insuflación del balón de tubo endotraqueal.